Informe de TC de tórax
Descripción de hallazgos: Vía aérea principal permeable. No identifico focos de condensación. Pequeño nódulos sólidos indeterminados de 4 mm y 2 mm en lóbulo medio (imágenes 121 y 152) y otro de 2 mm en el segmento basal lateral del lóbulo inferior izquierdo (imagen 195) . No se identifica derrame pleural ni neumotórax. Corazón de tamaño normal, sin derrame pericárdico significativo. Grandes vasos mediastínicos de trayecto y calibre normal. Ateromatosis aórtica y de vasos supraaórticos. No se identifican adenopatías mediastínicas. Esqueleto óseo torácico sin lesiones de aspecto agresivo. Divertículos de colon no complicados.
Impresión: Sin signos de neumonía. Pequeño nódulos sólidos menores a 4 mm, indeterminados. Ateromatosis cálcica de la aorta y vasos supraaórticos. Divertículos de colon no complicados.